INFORME DE TC DE TÓRAX
HALLAZGOS: Árbol traqueo-bronquial principal permeable. No se observan imágenes de condensación ni nódulos mayores de 5 mm. Enfisema centrolobulillar y paraseptal moderado a severo de predominio en lóbulos superiores, con algunas bulas de hasta 39 mm. Leve retículo, bronquioectasias y bronquioloectasias hacia ambas bases pulmonares. Superficies pleurales y pericardio sin alteraciones. Corazón aumentado de tamaño a expensas de ambas aurículas. Ateromatosis coronaria. El tronco de la arteria pulmonar mide 31 mm. Resto de los grandes vasos mediastínicos de trayecto y calibre conservado. Ateromatosis de aorta ascendente, arco, porción descendente y vasos supraórticos. Linfonodos mediastínicos levemente aumentados de tamaño, sin cambios significativos al comparar con un estudio del año 2013. Algunos linfonodos calcificados. Fractura por aplastamiento del cuerpo vertebral de T11 y L2, la primera visible y presente previamente. Aumento de la cifosis dorsal, sin cambios. Quiste cortical renal izquierdo.
IMPRESIÓN: Enfisema centrolobulillar y paraseptal moderado a severo con leve fibrosis basal. Leve cardiomegalia. Leve aumento de calibre de la arteria pulmonar. Ateromatosis aórtica y coronaria.